Antecedentes clínicos:
Sospecha EPD Mesenquimopatia en estudio. Sospecha esclerodermia.

Descripción de hallazgos:
Tráquea y bronquios principales permeables. Estructuras vasculares mediastínicas de trayecto y calibre normales. No se observa linfonodos mediastínicos aumentados de tamaño. Corazón de tamaño normal. Pericardio fino. Leve dilatación de esófago distal. No se observan signos de enfermedad pulmonar intersticial. No se observan nódulos pulmonares sospechosos.

Impresión diagnóstica:
Sin evidencia de enfermedad intersticial.